Hallazgos: Examen técnicamente adecuado, con buena opacificación de la arteria pulmonar y sus ramas. No se observan defectos de llene en el árbol arterial pulmonar compatibles con trombos. Tronco de la arteria pulmonar de 26 mm de diámetro. La aorta ascendente mide 35 mm. Cámaras cardiacas de tamaño conservado, con relación VD/VI < 1. Grandes vasos mediastínicos sin alteraciones. No se observan linfonodos mediastínicos aumentados de tamaño. Superficies pleurales y pericardio sin alteraciones. Árbol traqueo-bronquial principal permeable. Areas parchadas de opacidad en vidrio esmerilado de distribucion peribronquial, en el lobulo inferior izquierdo. Nódulo de 5 mm en el segmento basal lateral del lóbulo inferior izquierdo. Nódulo de 6 mm en el segmento superior del lóbulo inferior derecho. Nódulo de 4.5 mm en segmento lateral del lóbulo inferior derecho. Nódulo de 4 mm en el segmento lingular inferior Fractura del arco posterior de la cuarta costilla derecha, levemente cabalgada. Fracturas costales en el quinto y sexto arco costal bilateral.
Impresión diagnóstica: Examen sin evidencias de tromboembolismo pulmonar. Fracturas costales bilaterales. Areas parchadas de opacidad en vidrio esmerilado en el lobulo inferior izquierdo. Considerar proceso inflamatorio infeccioso en evolucion. Nódulos pulmonares bilaterales, se sugiere control en un año.